Tomografía computada de tórax

Descripción de hallazgos:
Árbol tráqueo-bronquial principal permeable, irregularidad de la pared posterior de la traquea a nivel area de cambios inflamatorios mediastínicos. Grandes vasos mediastínicos de trayecto y calibre normal. Neumomediastino y aumento de volumen de partes blandas mediastínicas, tanto en el compartimiento supraortico como mediastino anterior y medio. Pulmones bien insuflados. Áreas basales de aumento de la atenuación con broncograma aéreo y con signos de disminución de volumen que probablemente corresponden a atelectasias. Opacidad redondeada basal izquierda en contacto con derrame pleural presenta vasos aferentes y líneas densas irregulares adyacentes que puede corresponder a una atelectasia redonda. Derrame pleural bilateral. No se observa linfonodos mediastínicos aumentados de tamaño. Corazón de tamaño normal.

Impresión:
Cambios inflamatorios mediastínicos, probablemente en el contexto post-quirúrgico. Atelectasias en ambos lóbulos inferiores, atelectasia redonda basal derecha. Leve derrame pleural bilateral.